TOMOGRAFÍA COMPUTADA DE TÓRAX

HALLAZGOS:
Se obtiene contraste adecuado de la arteria pulmonar y sus ramas. No se observa defecto de llene sugerente de trombo. Tronco de a arteria pulmonar de calibre normal. Signos de edema intersticial en ambos pulmones caracterizados por aumento de grosor del intersticio axial peribroncovascular y septos interlobulillares engrosados. Derrame pleural bilateral de moderada cuantía. Imágenes de condensación en ambos lóbulos inferiores, posiblemente por fenómenos de atelectasia pasiva secundario al derrame pleural. Linfonodos mediastínicos paratraqueales, subcarinal y paracardiacos aumentados de tamaño. Linfonodos de la cadena mamaria derecha aumentados de tamaño